Informe de TC de tórax
Hallazgos: Vía aérea principal permeable. No se observa focos de condensación ni nódulos pulmonares de aspecto sospechoso. Atelectasias segmentarias en los lóbulos inferiores. No se observa derrame pleural. Grandes vasos mediastínicos permeables y de calibre normal. Corazón de tamaño normal. No se observa derrame pericárdico. Finas calcificaciones en los velos de la válvula aórtica. No se identificaron adenopatías ni lesiones óseas de carácter agresivo.
Impresión diagnóstica: Atelectasias bibasales.